Tomografía computada de tórax
Hallazgos: Árbol traqueo-bronquial principal permeable, con algunas imágenes nodulares endotraqueales y bronquiales, la mayoría se modifica con la tos, con aspecto de secreciones. Atelectasias bibasales. Dos pequeños nódulos de 2 y 3 mm pulmonares derechos, inespecíficos. No se observan linfonodos mediastínicos aumentados de tamaño. Corazón de tamaño conservado. Pericardio sin alteraciones. Grandes vasos mediastínicos de trayecto y calibre normales. No se observa derrame pleural. Esqueleto torácico sin lesiones destructivas.
Impresión: Examen sin hallazgos significativos.